INFORME DE TC DE TÓRAX

DESCRIPCIÓN DE HALLAZGOS:
Tubo traqueal bien posicionado. Extensa alteración pulmonar difusa caracterizada por aumento de la densidad en vidrio esmerilado, pequeñas áreas de consolidación, engrosamiento de los septos interlobulillares, lo que predomina en los lóbulos superiores. Pequeñas consolidaciones lobulillares en el lóbulo inferior derecho. Moderado derrame pleural bilateral, sin variación significativa. Leve cantidad de secreciones ocupando parcialmente el lumen del bronquio derecho. No se demostró adenopatías mediastínicas. Sonda de alimentación por esófago torácico con extremo a nivel gástrico. Leve derrame pericárdico. Corazón de tamaño normal, calcificación severa de arterias coronarias. Fracturas del sexto al noveno arcos costales posteriores derechos, y del 6º al 10º arco costales anteriores derechos. Existe aumento difuso de la densidad del tejido adiposo subcutáneo, y del mediastino.

IMPRESIÓN:
Extensas opacidades pulmonares bilaterales nuevas, con focos lobulillares de consolidación y vidrio esmerilado como hallazgos predominantes, plantea como primera posibilidad una neumonía multifocal. Derrame pleural bilateral sin cambios significativos. Múltiples fracturas costales. Edema generalizado. Ateromatosis coronaria.